Hallazgos: Vía aérea principal permeable. No se observa focos de condensación. Imagen quística pulmonar aislada de 6 mm en el lóbulo superior derecho, inespecífica. No se observa nódulos pulmonares mayores de 4 mm. Leve engrosamiento pleural apical bilateral. No se observa derrame pleural. Grandes vasos mediastínicos permeables, con placas de ateroma hipodensas en aorta descendente. Pequeña saliente de perfil sacular en el aspecto inferolateral del arco aórtico, descrito en examen previo. Corazón de tamaño normal. Linfonodos mediastínicos de tamaño normal. Reservorio subcutáneo pectoral derecho con catéter con extremo distal en aurícula derecha. Esqueleto torácico sin lesiones destructivas.
Impresión: Sin signos de diseminación secundaria y sin cambios.